TC de tórax

Descripción de hallazgos:
Árbol tráqueo-bronquial principal permeable, con algunas secreciones en el bronquio intermedio derecho. Pulmón derecho disminuido de volumen, con una condensación - atelectasia del lóbulo inferior derecho que presenta un área periférica sugerente de cavitación, asociado a moderado derrame pleural con signos de loculación, hallazgos que no se encontraban presentes en estudio previo. Banda atelectásica en el lóbulo medio. Persisten áreas en vidrio esmerilado y retículo de predominio subpleural, asociado a bronquiectasias por tracción y patrón en panal. Enfisema centrolobulillar, de predominio apical. Grandes vasos mediastínicos de trayecto y calibre normal. Ateromatosis cálcica de aorta torácica. Linfonodos mediastínicos aumentados de tamaño, de hasta 20 mm paratraqueal inferior derecho el cual impresiona tener un centro de menor densidad. Corazón de tamaño normal. Pericardio sin ateraciones. Esqueleto torácico sin lesiones.

Impresión:
Moderado derrame pleural derecho con signos de loculación, asociado a foco de condensación- atelectasia basal, con signos de cavitación. Enfermedad pulmonar fibrosa difusa. Enfisema pulmonar. Adenopatias mediastinicas. Al menos una presenta un centro que impresiona hipodenso en este estudio no contrastado.